Hallazgos: Examen técnicamente adecuado, con buena opacificación de la arteria pulmonar y sus ramas. No se observa defectos de llene en las ramas de la arteria pulmonar compatibles con trombos. Tronco de la arteria pulmonar de 27 mm. Corazón de tamaño aumentado, por leve crecimiento de la aurícula izquierda, con relación VD/VI <1. Grandes vasos mediastínicos de trayecto normal. La aorta ascendente mide 41 mm. No se observa linfonodos mediastínicos mayores de 10 mm. Tráquea y bronquios principales permeables. No se observa imágenes de condensación. Atelectasias subsegmentarias bibasales. Nódulo en vidrio esmerilado de 4 m en el segmento lateral del lóbulo medio (imagen 162). Se han resuelto las opacidades de relleno alveolar descritas previamente, persistiendo extensas áreas de vidrio esmerilado. Superficies pleurales y pericardio sin alteraciones. Lesión de densidad de tejido adiposo en la musculatura paravertebral izquierda, posiblemente lipoma. No se observa lesiones óseas traumáticas ni destructivas. Lesión esclerótica cortical de aspecto no agresivo en arco anterior de tercera costilla izquierda, sin cambios.
Impresión diagnóstica: Examen sin evidencia de tromboembolismo pulmonar. Dilatación de aorta ascendente. Resolución del compromiso inflamatorio pulmonar bilateral. Resto sin cambios significativos.